TC de tórax

Descripción de hallazgos:
Examen técnicamente limitado, con buena opacificación de la arteria pulmonar y sus ramas principales, aunque con artefacto de movimiento y menor contraste en las ramas segmentarias de ambas bases pulmonares. Dudoso defecto de llene hipodenso y menor representación distal de la rama para el segmento basal posterior del lóbulo inferior derecho. Tronco de la arteria pulmonar de 26 mm de diámetro. Cámaras cardiacas de tamaño conservado, con relación VD/VI < 1. Calcificaciones coronarias y de los planos valvulares mitral y aórtico. Pericardio fino. Grandes vasos mediastínicos de trayecto calibre habitual. Ateromatosis aórtica y de troncos supraaórticos. Catéteres venosos yugular derecho y de inserción periférica con extremos distales en vena cava superior. No se observan linfonodos mediastínicos aumentados de tamaño. Se ha resuelto el derrame pleural derecho. Derrame pleural izquierdo leve, algo menor. Árbol traqueo-bronquial principal permeable. Secreciones mucosas en tráquea inferior. Foco de condensación basal derecho mejor delimitado que en estudio previo, de similar extensión. Atelectasia parcial del lóbulo inferior izquierdo, similar. Algunas opacidades centrolobulillares aisladas bilaterales de similar extensión y distribución. Leve enfisema pulmonar paraseptal. Nódulo sólido 3 mm en segmento apical de lóbulo superior derecho, sin cambios. Esqueleto torácico sin lesiones de aspecto agresivo. Nódulo tiroideo derecho, conocido. Ginecomastia bilateral. Sonda enteral con extremo distal en cuerpo gástrico.

Impresión:
Examen limitado, dudoso defecto de llene en rama basal posterior del lóbulo inferior derecho, que podría estar en contexto de tromboembolismo pulmonar. Foco de condensación del lóbulo inferior derecho que puede tener origen inflamatorio o isquémico, de similar extensión, mejor delimitado. Nodulillos centrolobulillares bilaterales de aspecto inflamatorio, sin cambios. Resolución del derrame pleural derecho y derrame pleural izquierdo leve, de menor cuantía. Resto del estudio sin cambios significativos.